TC de tórax

Hallazgos:
Se obtiene contraste adecuado de la arteria pulmonar. No se observa defectos de llene sugerentes de trombo hasta ramas segmentarias. Cámaras cardíacas de tamaño normal. Relación VD/VI menor a 1. Aorta y ramas supraaórticas sin alteraciones. Pulmones bien insuflados, sin sombras de condensación ni nódulos. No se observa derrame pleural. No se observa linfonodos mediastínicos aumentados de tamaño.

Impresión:
Examen negativo para tromboembolismo pulmonar.